Hallazgos:
Tráquea y bronquios permeables. Parénquima pulmonar de estructura normal, sin focos de condensación. Banda atelectásica subsegmentaria basales posteriores bilaterales. No se observa derrame pleural. Grandes vasos de trayecto y calibre conservado. Corazón de tamaño normal. Pericardio sin alteraciones. Linfonodos hiliares y mediastínicos normales. Fractura del extremo anterior de la cuarta costilla derecha. No se observa hematoma o aumento de partes blandas perilesional.

Impresión diagnóstica:
Bandas atelectásicas basales posteriores bilaterales. Pequeña fractura del aspecto anterior de la cuarta costilla derecha.